INFORME DE TC DE TÓRAX
DESCRIPCIÓN DE HALLAZGOS: Tráquea y bronquios principales permeables. Tubo traqueal mal posicionado, con su extremo insinuado en el bronquio fuente derecho. Condensación y atelectasia del lóbulo inferior izquierdo. Atelectasias subsegmentarias en el lóbulo inferior derecho, lóbulo medio y en la língula. Derrame pleural izquierdo con un componente loculado. Ha disminuido el derrame pleural derecho, actualmente laminar. Corazón de tamaño aumentado. Pericardio sin alteraciones. Grandes vasos mediastínicos de calibre normal. Como variante anatómica se observa la arteria subclavia derecha aberrante con origen en el arco aórtico y trayecto posterior al esófago y origen de la arteria carótida común derecha desde el arco aórtico. En este estudio ya no se observa el aumento de densidad del tejido adiposo del mediastino anterior ni las burbujas de gas asociadas. No se observan linfonodos mediastínicos aumentados de tamaño. Esqueleto torácico sin lesiones traumáticas ni infiltrativas evidentes. Sonda enteral avanzada hacia el estómago.
IMPRESIÓN DIAGNÓSTICA: Condensación y atelectasia del lóbulo inferior izquierdo. Derrame pleural izquierdo con un componente loculado. Tubo traqueal mal posicionado, con su extremo insinuado en el bronquio derecho. Atelectasias subsegmentarias bilaterales. Cardiomegalia.